Hallazgos:
Vía aérea principal permeable. No se observan focos de condensación. Algunas opacidades en banda y nodulares de márgenes mal definidos en vidrio esmerilado periféricas bilaterales, con mayor compromiso de las bases, de ellas confluente formando una lesión de aproximadamente 24 mm en el segmento anterior del lóbulo superior derecho subpleural, con leve retracción del parénquima adyacente. Leve enfisema pulmonar paraseptal. No se observa derrame pleural. Pequeños nódulos hipodensos tiroideos bilaterales. Oclusión completa por contenido hipodenso del segmento proximal de la arteria subclavia izquierda, a aproximadamente 8 mm de origen, en una extensión de 21 mm. Hacia distal, el vaso se encuentra permeable. La emergencia de la arteria vertebral izquierda es distal a la oclusión. Placas de ateroma parcialmente calcificadas parietales aórticas. Corazón de tamaño normal. Pequeñas calcificaciones coronarias. No se observa derrame pericárdico. No se identificaron adenopatías según criterio de tamaño. Pequeño linfonodos calcificados en el hilio derecho. Sin lesiones óseas de carácter agresivo.

Impresión:
Opacidades en banda y nodulares en vidrio esmerilado bilaterales, de naturaleza indeterminada. Oclusión proximal de arteria subclavia izquierda. Ateromatosis aortocoronaria.